TC de tórax

Descripción de hallazgos:
Vía aérea principal permeable. Escasas secreciones traqueales altas. Engrosamiento de las paredes bronquiales. Opacidades en vidrio esmerilado que comprometen todos los lóbulos pulmonares, de predominio en lóbulos superiores, la de mayor tamaño apical izquierda, que han variado de morfología y ubicación. Atelectasia pasiva parcial del LID. Trazas de enfisema centroacinar. Ha aparecido moderado derrame pleural derecho y laminar izquierdo. No se observa linfonodos mediastínicos aumentados de tamaño. Corazón de tamaño normal. Pericardio fino. Grandes vasos mediastínicos de trayecto y calibre normal. Ateromatosis aórtica. Origen de arteria vertebral izquierda en arco aórtico como variante. Gran colección en la pared tóraco-abdominal derecha, con componente sub y supra muscular (oblicuo externo), en relación al trayecto del catéter pleural tipo pigtail cuyo extremo distal se encuentra insinuado en cavidad pleural, con parte del trayecto fenestrado en la colección. Mide aproximadamente 52 x 97 x 330 mm en ejes ortogonales y cefalocaudal. No se observa lesiones óseas de aspecto agresivo.

Impresión:
Opacidades en vidrio esmerilado multifocales de predominio en lóbulos superiores, de aspecto inflamatorio-infeccioso. Leve enfisema pulmonar. Moderado derrame pleural derecho y laminar izquierdo. Atelectasia pasiva parcial del lóbulo inferior derecho. Extensa colección de la pared toráco-abdominal derecha con extremo distal del catéter pigtail insinuado en cavidad pleural.